Tomografía computada de tórax
Descripción de hallazgos: Derrame pleural bilateral. Múltiples nódulos pulmonares bilaterales de distintos tamaños, distribuidos al azar, el de mayor tamaño se ubica en el lóbulo inferior derecho segmento basal posterior y mide aproximadamente 3,3 cm de diámetro con un área hipodensa en su espesor sugerente de necrosis central. La mayoría de los nódulos presenta centro hipodenso. Septos interlobulillares engrosados en ambos pulmones. Numerosos linfonodos mediastínicos con centro hipodenso de aspecto similar a las lesiones pulmonares. Defecto de llene en la rama interlobar derecha, con extensión parcial hacia ramas segmentarias del lóbulo medio y lóbulo inferior. También se observa defecto de llene filiforme en arteria interlobar izquierda. Adenopatías hiliares bilaterales. El tronco de la arteria pulmonar se observa de calibre normal. La relación ventrículo derecho-ventrículo izquierdo es mayor a uno. No se observa derrame pericárdico. Extensas lesiones líticas expansivas en las vértebras T11 y T12, la primera de ellas con mayor compromiso de los arcos de los elementos posteriores e invasión del canal medular. Hernia hiatal.
Impresión diagnóstica: Hallazgos compatibles con metástasis pulmonares, mediastínicas y óseas. Trombos en ambas arterias interlobares . Signos de sobrecarga de ventrículo derecho.